TOMOGRAFÍA COMPUTADA DE TÓRAX
ANTECEDENTES: Tumor maligno de cabeza y cuello. Seguimiento. Tratamiento con radioterapia y cirugía.
HALLAZGOS: Vía aérea principal permeable. Cambios de aspecto secuelar actínico en la región apical de ambos pulmones. No se observa condensaciones ni nódulos de morfología sospechosa. Superficie pleural lisa, sin derrame. Grandes vasos mediastínicos permeables y de calibre normal. Dilatación de arterias bronquiales desde la aorta descendente proximal hacia ambos pulmones, de hasta 3 mm y de una arteria intercostal izquierda baja. Corazón de tamaño normal, no se observa derrame pericárdico. Nódulo sólido bien delimitado en el mediastino prevascular, de aproximadamente 24 mm en su diámetro mayor, sin alteración del tejido circundante, no presenta calcificaciones ni tejido adiposocontacta la vena innominada y los troncos supraaórticos, con fino plano de clivaje entre ambas estructuras. No se observa adenopatías. Glándula tiroides pequeña y heterogénea. Ausencia de músculo trapecio derecho. No se observa lesiones óseas destructivas o traumáticas. Quistes renales bilaterales. Calcificación puntiforme en el grupo caliciliar inferior de riñón derecho.
IMPRESIÓN: Sin evidencias de diseminación secundaria. Nódulo mediastínico anterior, que puede corresponder a timoma. Dilatación de arterias bronquiales.